Hallazgos:
Árbol traqueo-bronquial principal permeable. No se observa focos de condensación ni nódulos sospechosos. No se observa derrame pleural ni pericárdico. Corazón de tamaño normal. Grandes vasos mediastínicos de trayecto conservado. Placas parietales calcificadas en aorta, en territorio coronario izquierdo y en subclavia derecha. No se observa linfonodos mayores a 10 mm. Reservorio de quimioterapia en región pectoral izquierda con extremo distal de catéter en vena cava superior. Esqueleto torácico sin lesiones traumáticas ni infiltrativas.

Impresión diagnóstica:
Examen sin signos de diseminación intratorácica. Ateromatosis aorto-coronaria y en subclavia derecha.